Hallazgos: Vía aérea principal permeable. No se observa focos de condensación ni nódulos sospechosos. No se observa derrame pleural. Grandes vasos mediastínicos permeables. Tronco arterial pulmonar mide 28 mm. Corazón de tamaño normal. No se observa derrame pericárdico. No se observa adenopatías. Nódulo tiroideo izquierdo hipodenso de 8 mm. Esqueleto torácico sin lesiones traumáticas o destructivas.
Impresión diagnóstica: Nódulo tiroideo izquierdo.